TOMOGRAFÍA COMPUTADA DE TÓRAX
HALLAZGOS: Árbol traqueo-bronquial principal permeable. Atelectasia subsegmentaria basal izquierda. Cambios cicatriciales en la región apical del pulmón izquierdo, sin cambios. Focos de condensación periférico en el segmento basal posterior del LID. Se ha resuelto la opacidad en vidrio esmerilado peribroncovascular de la língula, apareciendo otras áreas de vidrio esmerilado peribroncovasculares y opacidades en banda en el lóbulo superior derecho, lóbulo medio y los segmentos superiores y basales posteriores de ambos lóbulos inferiores. No se observa nódulos pulmonares mayores de 4 mm. No se observa derrame pleural. Pequeñas calcificaciones en la superficie pleural basal del lóbulo inferior derecho. Pericardio sin alteraciones. Corazón de tamaño normal. Grandes vasos mediastínicos de trayecto y calibre normales. No se observa linfonodos mediastínicos mayores a 10 mm. Esqueleto torácico sin lesiones traumáticas ni infiltrativas evidentes.
IMPRESIÓN DIAGNÓSTICA: Compromiso alveolar multifocal de comportamiento migratorio, considerar neumonía organizada. El foco de condensación del lóbulo inferior derecho puede estar en este mismo contexto o ser de origen inflamatorio.